Informe de TC de tórax

Hallazgos:
Raíz aórtica y aorta ascendente de calibre normal y sin alteraciones parietales. Endoprótesis que cubre desde el arco aórtico hasta el tercio medio de aorta torácica descendente, con elementos indemnes, sello proximal completo, y ausencia de flujo en el lumen excluido en su tercio proximal y tercio medio. En su extremo distal se observa aposición incompleta, y disección residual de aorta torácica descendente distal y aorta abdominal hasta el origen de arterias renales, cuyo diámetro máximo es de aproximadamente 43 mm, lo que no ha variado significativamente. Origen conjunto de la carótida izquierda y el tronco braquiocefálico que se observan permeables sin disección. Puente carotídeo subclavia izquierda permeable. Arteria subclavia izquierda ocluida en origen con flujo distal. Arteria pulmonar de calibre conservado. No hay derrame pleural ni pericárdico. Tráquea y bronquios principales permeables, parénquima pulmonar adecuadamente insuflado, sin imagen de condensación ni nódulos. Atelectasia parcial del lóbulo inferior izquierdo.

Impresión diagnóstica:
Control de disección y endoprotesis de la aorta torácica, sin cambios significativos respecto a estudio previo. Disección residual de aorta torácica descendente distal, con dilatación que no ha variado.